HALLAZGOS: Arteria pulmonar y sus ramas lobares y segmentarias permeables, de calibre y trayecto conservados, sin imágenes intraluminales sugerentes de trombos. Aorta de trayecto y calibre normales Cavidades cardíacas de características habituales. No observo linfonodos mediastinicos aumentados de tamaño. Tráquea y bronquios principales permeables. Condensación basal izquierda, con derrame pleural bilateral mayor a izquierda y derrame cisural izquierdo. Resto de los pulmones no presentan nódulos ni focos de condensación.
IMPRESIÓN: Exámen sin signos actuales de TEP hasta ramas segmentarias. Condensación basal izquierda. Derrame pleural bilateral mayor a izquierda..